Informe de TC de tórax
Hallazgos: Árbol tráqueo-bronquial principal permeable. Grandes vasos mediastínicos de trayecto y calibre normal. Pulmones bien insuflados, sin sombras de condensación ni nódulos. No se observa derrame pleural. Adenopatías paracardiacas bilaterales el mayor de 8 mm. en el eje menor. Corazón de tamaño normal. Esófago de calibre aumentado a lo largo de todo su trayecto.
Impresión: Etapificacion neoplasia gástrica. Adenopatías paracardiacas bilaterales.